Hallazgos: Tráquea y bronquios principales permeables, de calibre conservado. No se observa focos de condensación. Pequeño nódulo de 3 mm en el segmento lateral del lóbulo medio derecho (imagen 97), sin cambios. Bandas atelectásicas de aspecto cicatricial en el lóbulo medio y la língula, sin variaciones. No se observa derrame pleural. Corazón de tamaño normal. Vasos mediastínicos de trayecto y calibre normales. Calcificaciones parietales en aorta y arterias coronarias. Linfonodo cervical inferior izquierdo de 7 mm y paraaórtico posterior de 7 mm, sin variaciones. Ateromatosis aórtica. Incidentalmente se observan fracturas costales derechas antiguas.
Impresión: Examen sin cambios al comparar con estudio previo. INFORME PACIENTE PROTOCOLO SEGÚN RECIST V 1.1 LESIONES TARGET Nº Órgano Subsitio Medidas (mm) 1 Ganglio Cervical inferior izquierdo 7 2 Ganglio Mediastino posterior (periaórtico) 7 3 4 5 6 7 8 9 10 Sumatoria Total 14 LESIONES NO TARGET Nº Órgano Subsitio 1 Mediastino Periaórticas Presente Ä 2 3 4 5 6 7 8 9 10 LESIONES NUEVAS Nº Órgano Subsitio Medidas (mm) 1 NO NO 2 3